Informe de TC de tórax

Hallazgos:
Examen técnicamente limitado artefactos de movimiento. Árbol tráqueo-bronquial principal permeable. Grandes vasos mediastínicos de trayecto y calibre normal. Aterosclerosis aórtica Pulmones bien insuflados. Foco de condensación cavitado en el segmento posterior del lóbulo superior derecho. Condensación parcheada en ambos lóbulos inferiores y focos de condensación peribronquial bilateral asociado a opacidades nodulares en vidrio esmerilado también peribronquiales. Derrame pleural bilateral leve, mayor a derecha Linfonodos mediastínicos levemente aumentados de tamaño pretraqueales. Corazón de tamaño normal. Vía venosa bien situada.

Impresión diagnóstica:
Hallazgos compatibles con múltiples focos de neumonia, uno de ellos cavitado. Derrame pleural bilateral leve mayor a derecha.